Tomografía computada de tórax
Hallazgos: Cambios postquirúrgicos de lobectomía inferior derecha asociado a engrosamiento pleural basal residual, sin cambios. Tráquea y bronquios principales permeables. Fenómenos de impactación mucosa de la vía aérea distal multisegmentarios, especialmente a derecha. Ha aparecido un foco de vidrio esmerilado de 13 mm, en el segmento medial del lóbulo medio y nódulos centrolobulillares en configuración de "árbol en brote" en el segmento basal anteromedial del lóbulo inferior izquierdo. El foco del segmento lateral del lóbulo medio descrito en examen previo, así como los micronódulos en "árbol en brote" del mismo segmento impresionan de menor magnitud y densidad, siendo menos evidente en este control. Persiste sin cambios significativos la opacidad peribroncovascular del segmento posterior del lóbulo superior derecho y el nódulo en vidrio esmerilado de 4 mm ubicado en el segmento basal Grandes vasos mediastínicos de trayecto y calibre normales. Ateromatosis coronaria. Linfonodos mediastínicos parcialmente calcificados. No se observa linfonodos aumentados de tamaño. Imagen esclerótica en el aspecto lateral de la 7ma costilla derecha, no ha presentado variaciones. Cambios degenerativos de la columna dorsal. Pequeña lesión hipodensa de aspecto quístico en lóbulo hepático izquierdo.
Impresión diagnóstica: Regresión parcial de las opacidades alveolares del lóbulo medio. Aparición de foco de vidrio esmerilado en el segmento medial del lóbulo medio y de nódulos centrolobulillares en lóbulo inferior izquierdo, de posible origen inflamatorio. Pequeño nódulo pulmonar en vidrio esmerilado izquierdo y opacidad focal del segmento posterior del lóbulo superior derecho, sin cambios. Ateromatosis coronaria.